Informe de TC de tórax

Hallazgos:
Secreciones en el bronquio fuente derecho. Ha disminuido del derrame pleural derecho al comparar con estudio anterior. El derrame pleural izquierdo persiste sin variaciones significativas. Condensación y atelectasia en ambos lóbulos inferiores, también de menor cuantía que en estudio anterior. Algunas opacidades de relleno alveolar en el lóbulo inferior derecho, no están en relación directa con el derrame pleural. Han disminuido las opacidades en vidrio esmerilado de los lóbulos superiores y el lóbulo medio. Grandes vasos mediastínicos sin variaciones. Aumento de calibre del tronco de la arteria pulmonar, mide 32 mm. Ateroesclerosis aórtica y coronaria. Corazón de tamaño normal. Leve cantidad de líquido pericárdico. Bocio nodular con extensión intratorácica. Vía venosa en aurícula derecha. Sonda enteral avanzada al abdomen.

Impresión:
Disminución de los focos de relleno alveolar y vidrio esmerilado al comparar con estudio previo. Disminución del derrame pleural derecho. Aumento de calibre del tronco de la arteria pulmonar. Bocio nodular con extensión intratorácica, sin cambios.